Tomografía computada de tórax

Descripción de hallazgos:
Árbol tráqueo-bronquial principal permeable. Grandes vasos mediastínicos de trayecto y calibre normal. Tronco de la arteria pulmonar mide 22 mm. Corazón de tamaño normal. Leve cantidad de líquido pericárdico. Pulmones bien insuflados, Se observa condensación multifocal, de predominio peribronquiolar, opacidades en vidrio esmerilado de distribución en parches y algunos nódulos peribronquiales. Se observa leve derrame pleural mayor a izquierda. No se observa linfonodos mediastínicos aumentados de tamaño.

Impresión:
Signos de neumonia multifocal. Discreto derrame pleural.